Tomografía computada de tórax

Descripción de hallazgos:
Árbol traqueo-bronquial principal permeable, con alguna secreciones bronquiales. Engrosamiento concéntrico de la tráquea cervical y la región proximal torácica, de hasta 4 mm de grosor Persiste engrosamiento de las paredes bronquiales de predominio hacia los lóbulos inferiores, de menor cuantía que en estudio previo. Imágenes aisladas de enfisema centrolobulillar. Remisión prácticamente completa de focos de condensación en el lóbulo inferior izquierdo. Banda atelectásicas basales subsegmentarias bilaterales. No se observa imágenes de condensación Nódulo completamente calcificado, de aspecto benigno, en el segmento anterior del lóbulo superior derecho, sin cambios Nódulo pulmonar sólido de 3 mm (imagen 238) en el segmento medial del lóbulo medio. No han aparecido otros nódulos pulmonares. No se observa derrame pleural. Pericardio fino. Corazón de tamaño normal. Tenue ateromatosis coronaria Grandes vasos mediastínicos de trayecto y calibre conservados. Placas de ateroma parcialmente calcificadas de predominio en el arco aórtico y aorta descendente. Reservorio de quimioterapia sobre el músculo pectoral mayor derecho, con extremo distal del catéter insinuado en vena cava superior No se observa linfonodos mediastínicos aumentados de tamaño. No se observa lesiones óseas traumáticas ni infiltrativas.

Impresión:
Engrosamiento concéntrico de la pared de la tráquea, posiblemente secundario al tratamiento con radioterapia. Pequeña opacidad nodular en el lóbulo medio que no era evidente en estudio anterior. Remisión prácticamente completa de focos inflamatorio-infecciosos. Leve enfisema centrolobulillar Ateromatosis aorto-coronaria.